Informe de TC de tórax
Hallazgos: Tubo traqueal bien posicionado. Parénquima pulmonar bien insuflado, presentando atelectasia subsegmentaria bibasal, y algunos focos de atrapamiento aéreo. Nódulo de 4 mm en lóbulo superior derecho (imagen 83) con características de linfonodo. Corazón y vasos mediastínicos calibre y trayecto conservados, cambios postquirúrgicos , con prótesis mecánicas mitral y aórtica. Aorta y arteria pulmonar de calibre normal. Catéter de hemodiálisis derecho con extremo en la aurícula derecha. Vía venosa de acceso periférico a derecha con extremo en aurícula derecha. No observo derrame pleural ni pericárdico. En el esqueleto torácico no hay evidencia de lesión destructiva, esternotomía en consolidación parcial. No observo colecciones mediastínicas.
Impresión: Atelectasias basales. Cambios postquirúrgicos de recambio valvular, sin evidencia de complicación local a esta modalidad estudio.